Antecedentes clínicos: Sepsis severa de foco pulmonar. NAC multifocal en Rx portátil. Insuficiencia respiratoria con requerimiento de VMNI. Leucemia linfocítica crónica sin tratamiento.
Hallazgos: Árbol traqueo-bronquial principal permeable. Disminución de los focos de condensación pulmonar bilaterales y regresión del foco de condensación apical izquierdo. Persisten algunos focos de relleno alveolar bilaterales. Progresión del tamaño y número de las lesiones quísticas pulmonares bilaterales, las cuales han reemplazado en gran parte el parénquima de ambos lóbulos pulmonares superiores. Aumento de la extensión del vidrio esmerilado en el hemitórax derecho. Leve neumotórax izquierdo, con tubo de drenaje ingresando por la pared costal anterior izquierda, con su extremo distal ubicado en el tercio medio del hemitórax ipsilateral. Superficies pleurales y pericardio sin alteraciones. Corazón de tamaño normal. Grandes vasos mediastínicos de trayecto y calibre normales. Adenopatías mediastínicas paratraqueales bajas, a izquierda de menor tamaño y a derecha sin cambios. También han disminuido de tamaño las adenopatías subaórticas, axilares y cervicales bilaterales. Esqueleto torácico sin lesiones traumáticas ni infiltrativas evidentes.
Impresión diagnóstica: Disminución de los focos de condensación bilaterales con progresión del compromiso pulmonar a lesiones quísticas-neumatoceles bilaterales. Disminución del tamaño de las adenopatías mediastínicas, axilares y cervicales. Leve neumotórax izquierdo.